TC de tórax

Hallazgos:
Vía aérea principal permeable, con secreciones en el lumen de la tráquea. No se observan focos de condensación ni nódulos pulmonares sospechosos. No se observa derrame pleural ni pericárdico. Corazón de tamaño normal. Grandes vasos mediastínicos de calibre y trayecto normales. No se observan linfonodos mediastínicos de más de 10 mm de diámetro. Esqueleto torácico sin alteraciones destructivas.

Impresión:
Examen sin evidencia de diseminación intratorácica de su patología de base.